Informe de TC de tórax
Descripción de hallazgos: Tubo traqueal a 23 mm de la carina, en posición baja. Pulmones poco insuflados y con artefacto de movimiento que limita la interpretación. Vías venosas yugulares derecha e izquierda con extremos distales en vena cava superior. Vía aérea central permeable. Imágenes de consolidación de segmentos basales de ambos lóbulos inferiores con realce parenquimatoso homogéneo. Asocia leve derrame pleural bilateral, no loculado y con componente intracisural a derecha. Engrosamiento liso septal bilateral y opacidades en vidrio esmerilado de predominio central, de aspecto congestivo. Corazón de tamaño aumentado, con crecimiento de cavidades izquierdas. Severa dilatación del VD. Extensas calcificaciones coronarias Leve derrame pericárdico. Aorta torácica ascendente dilatada, mide hasta 44mm. Restantes segmentos de la aorta torácica de calibre normal. Placas ateromatosas mixtas en el arco y aorta descendente. Tronco de la arteria pulmonar de 30mm. Linfonodos mediastínicos menores de 10mm. Rasgos de fractura de aspecto reciente en algunos arcos costales anteriores bilaterales y cuerpo del esternón.
Impresión: Imágenes de consolidación en ambos lóbulos inferiores que impresionan más bien de origen atelectásico. Sobreinfección no es posible descartar. Signos de congestión pulmonar. Leve derrame pleural bilateral y pericárdico. Cardiomegalia, con dilatación de cavidades izquierdas. Enfermedad ateromatosa de vasos coronarios. Ateromatosis aórtica y leve elongación de la aorta ascendente. Leve dilatación del tronco de la arteria pulmonar. Fracturas costales anteriores bilaterales y en cuerpo del esternón de aspecto reciente.